Informe de TC de tórax

Hallazgos:
Persisten los cambios cicatriciales descritos previamente, bronquiectasias cilíndricas y varicosas. Persisten los cambios inflamatorios visualizados en estudios anteriores y algunas imágenes de impactación mucosa de la vía aérea. No se observa focos de condensación. En la base del del hemitórax derecho persiste un nódulo de 9 mm, sin variaciones al comparar con tomografía previa. Corazón y grandes vasos también sin variaciones. Aterosclerosis aórtica y coronaria. No se observan adenopatías hiliares o mediastínicas. Esteatosis hepátca.

Impresión diagnóstica:
Bronquiectasias bilaterales y nódulo pulmonar basal derecho sin cambios al comparar con estudio previo.